Tomografía computada de tórax
Hallazgos: Se obtiene contraste adecuado de la arteria pulmonar. Tronco de la arteria pulmonar de calibre normal. Defecto de llene en rama subsegmentaria basal posterior del lobulo inferior derecho. En tomografia previa se observaba defecto de llene en esa rama y en la rama segmentaria Dilatación del ventrículo derecho, con aumento del índice entre ventrículo derecho y ventrículo izquierdo mayor a 1. Árbol tráqueo-bronquial principal permeable. Tubo endotraqueal con su extremo distal a 2 cm de la carina. Compromiso difuso del parénquima pulmonar, caracterizado por panalización, bronquiectasias por tracción, engrosamiento reticular intralobulillar, de predominio basal y periférico. Opacidades en vidrio esmerilado, apicoposterior izquierdo y posterior del lóbulo superior derecho, que no se visualizaba en estudio previo. Enfisema de predominio paraseptal. No se observa derrame pleural. Adenopatías mediastínicas discretamente mayores en tamaño con respecto a examen previo. Aorta torácica con múltiples placas de ateromas calcificados
Impresión diagnóstica: Trombo en rama subsegmetaria del lobulo inferior derecho (posiblemente residuo de evento previo) Enfermedad pulmonar difusa con características de UIP. Focos de vidrio esmerilado y condensación que podrían corresponder a infección agregada o fase acelerada de su UIP. Signos de sobrecarga ventricular derecha. Ateromatosis cálcica de la aorta torácica